Hallazgos:
Vía aérea principal permeable. Tráquea algo dilatada. No se observa focos de condensación ni nódulos pulmonares de carácter sospechoso. Pequeños nódulos calcificados pulmonares bilaterales, benignos. Enfisema paraseptal sustancial, con bulas apicales derechas de hasta 47 mm y centrolobulillar confluente. Superficie pleural lisa, sin derrame. Pequeña hernia diafragmática posterior derecha con contenido adiposo. Dilatación del tronco de la arteria pulmonar, mide 39 mm (última tomografía 36 mm). Destaca dilatación acentuada de cámaras cardíacas derechas, especialmente del VD, significativamente mayor que en estudio previo. Leve cantidad líquido pericárdico. Calcificaciones en arterias coronarias. Aorta de calibre normal, con placas calcificadas parietales, así como los troncos supraaórticos. Esófago dilatado en forma difusa, con contenido alimentario de retención. No se observa adenopatías. Calcificaciones mamarias derechas. No se observa lesiones óseas destructivas.

Impresión:
Extenso enfisema pulmonar. Signos tomográficos de hipertensión pulmonar, con progresión respecto a estudio previo. Dilatación esofágica. Ateromatosis aórtica y coronaria. Mínimo derrame pericárdico.